TC de tórax

Hallazgos:
Árbol traqueo-bronquial principal permeable. No se observan focos de condensación ni nódulos sospechosos. Granulomas calcificados bilaterales, menores de 3 mm. Leve enfisema pulmonar de predominio paraseptal y más evidente en ápices pulmonares. Superficies pleurales y pericardio sin alteraciones. Corazón de tamaño normal. Finas calcificaciones coronarias. Grandes vasos mediastínicos de trayecto y calibre normales. Placas ateromatosas calcificadas aórticas y de troncos supraaórticos. No se observan linfonodos mediastínicos aumentados de tamaño. Hernia hiatal por deslizamiento con ascenso de la unión esofagogástrica y parte del fondo del estómago al tórax. Esqueleto torácico sin lesiones traumáticas ni destructivas evidentes, con cambios degenerativos multisegmentarios.

Impresión diagnóstica:
Leve enfisema pulmonar. Ateromatosis aórtica, coronaria y de troncos supraaórticos. Hernia hiatal.